Tomografía computada de tórax

Hallazgos:
Pulmones de volumen levemente disminuido. Árbol traqueo bronquial principal permeable. Se confirma compromiso pulmonar difuso caracterizado fundamentalmente por áreas de panalización de distribución periférica, de predominio en lóbulos inferiores, si bien comprometen todos los lóbulos, se asocian a algunos focos pequeños periféricos, de relleno alveolar y áreas de enfisema de similar distribución. No observo derrame pleural. En el mediastino la aorta y la arteria pulmonar son de calibre normal. Adenopatías en ubicación paratraqueal inferior y subcarinales. No observo alteraciones pericárdicas y el corazón es de tamaño normal. En los cortes que incluyen abdomen, llama la atención la presencia de aerobilia en radículas izquierdas.

Impresión:
Enfisema asociado a fibrosis, con panalización predominante por lo que es compatible con UIP. Aerobilia.